Informe de TC de tórax

Hallazgos:
Examen técnicamente adecuado, con buena opacificación de la arteria pulmonar y sus ramas. No se observan defectos de llene en el árbol arterial pulmonar compatibles con trombos. Tronco de la arteria pulmonar de 29 mm de diámetro. Gran cardiomegalia con relación VD/VI < 1. Grandes vasos mediastínicos sin alteraciones. Ateromatosis mixta aórtica y coronaria. El linfonodo paratraqueal inferior izquierdo aumentado de tamaño de hasta 12 mm de diámetro. No se observan linfonodos mediastínicos aumentados de tamaño. Gran bocio a expensas del lóbulo tiroideo derecho con algunas calcificaciones puntiformes en su interior, el cual presenta extensión intratorácica extensión intratorácica. Severo derrame pleural bilateral de mayor cuantía a derecha. Pericardio sin alteraciones. Árbol traqueo-bronquial principal permeable. Pulmones hipoinsuflados, con tenues vidrio esmerilado de predominio en la zona declive, probablemente secundaria a hipoinsuflación. No se identifican imágenes de condensación ni nódulos mayores a 5 mm de diámetro evidentes. Atelectasia de ambos lóbulos inferiores y de los segmentos posteriores de los lóbulos superiores. Esqueleto torácico con cambios degenerativos y pequeña lesión esclerótica de 7 mm de diámetro, redondeada en el cuerpo vertebral de T9 y una densidad de 1301 UH, sugerente de enostosis.

Impresión:
Examen sin evidencias de tromboembolismo pulmonar. Derrame pleural severo bilateral de leve mayor cuantía a izquierda el que produce atelectasias de ambos lóbulos inferiores y los segmentos posteriores de ambos lóbulos superiores. Cardiomegalia. Ateromatosis aórtico coronario. Gran bocio tiroideo con calcificaciones puntiformes y extensión intratorácica. Adenopatía paratraqueal inferior izquierda.